TOMOGRAFÍA COMPUTADA DE TÓRAX

HALLAZGOS:
Arbol tráqueo bronquial principal permeable. Leve engrosamiento bronquial bilateral. No hay focos de condensación. Nódulo de forma triangular en el segmento ápico posterior izquierdo de 3 mm. y en segmento lateral del lóbulo medio de 2.5 mm., sin cambios con respecto a examen previo. Han aparecido opacidades en vidrio esmerilado en ambos campos pulmonares, parcheados en la mitad superior de ambos pulmones. No se observa derrame pleural. Superficies pleurales y pericárdicas sin alteraciones. Corazón de tamaño normal. Grandes vasos mediastínicos de tamaño y trayecto conservado. Aorta ascendente mide 29 mm., descendente 20 y tronco arteria pulmonar 24 mm. Ateromatosis aórtica. No se observan linfonodos mediastínicos mayores a 10 mm. Parénquima tiroídeo sin alteraciones. Esqueleto óseo.

IMPRESIÓN:
Patrón en vidrio esmerilado bilateral, con mayor probabilidad cambios inflamatorios. Correlacionar con antecedentes clínicos. Nódulos pulmonares de naturaleza indeterminada, sin cambios. Ateromatosis aórtica.